Hallazgos:
Árbol traqueo-bronquial principal permeable. No observo imágenes de condensación. Nódulos calcificados bilaterales, benignos. No han aparecido nódulos de aspecto sospechoso. Superficies pleurales y pericardio sin alteraciones. Corazón con leve dilatación del VI, que mide 53 mm de diámetro. Grandes vasos mediastínicos de trayecto y calibre conservado. No se identifican adenopatías mediastínicas según criterio de tamaño. Lesión ósea mixta con componente lítico y esclerótico en el aspecto inferior de L1, de aproximadamente 24 mm, que no estaba presente en imágenes de abdomen del 2015. También aparecido una lesión esclerótica en el aspecto anterior del cuerpo vertebral L2.

Impresión diagnóstica:
Aparición de lesiones óseas lumbares superiores, de naturaleza indeterminada, que se sugiere estudiar dirigidamente.